Tomografía computada de tórax

Hallazgos:
Examen con artefacto de movimiento. Tráquea y bronquios fuente permeables. Engrosamiento bronquial y traqueal difuso. Pulmones poco insuflados. Foco de condensación-atelectasia de predominio periférico en segmentos basales izquierdos y en el segmento basal posterior derecho. Cambios fibrosos pleuroparenquimatosos apical derecho asociado a atelectasia parcial del lóbulo superior ipsilateral. Nódulos calcificados en pulmón derecho sin significado patológico. No identifico derrame pleural ni neumotórax. Corazón de tamaño normal, sin derrame pericárdico. Calcificación del plano valvular aórtico. Grandes vasos mediastínicos de trayecto y calibre normales. Ateromatosis parcialmente calcificada aórtica, de vasos supraaórticos y coronarias. No identifico adenopatías mediastínicas. Tiroides aumentada de tamaño con múltiples nódulos bilaterales hipodensos de hasta 13 mm a derecha. No identifico lesiones óseas de aspecto agresivo en esqueleto torácico. Disminución de altura y acuñamiento de los cuerpos vertebrales de C5-C6 con esclerosis y destrucción de la plataformas vertebrales adyacentes de aspecto secuelar. Sin aumento de volumen otras las partes blandas perivertebrales a este nivel.

Impresión diagnóstica:
Focos de condensación - atelectasias basales bilaterales, mayor a izquierda. Engrosamiento bronquial difuso, posiblemente de origen inflamatorio - Infeccioso. Cambios fibrosos pleuroparenquimatosos apicales derechos con atelectasia parcial del lóbulo superior ipsilateral. Bocio a expensas de nódulos tiroideos, que se sugieren estudiar de forma diferida y dirigida.